Informe de TC de tórax

Hallazgos:
Arbol traqueo bronquial principal pemeable. Cambios post quirúrgicos de resección del lóbulo medio, con imagen fusiforme hipodensa en relación a las suturas metálicas, de 29 x 15 mm. No se observan nódulos de aspecto sospechoso mayores a 4 mm. No se observan focos de condensación. No se identifica derrame pleural. Corazón de tamaño normal. Grandes vasos mediastínicos de trayecto y calibre conservado. No se observan linfonodos mediastínicos mayores a 10 mm. No se observan lesiones óseas traumáticas ni destructivas en el esqueleto óseo torácico.

Impresión diagnóstica:
Cambios post quirúrgicos de segmentectomía del lóbulo medio, con un contenido hipodenso en relación al plano de las suturas metálicas.